INFORME DE TC DE TÓRAX
HALLAZGOS: Tráquea y bronquios principales permeables. No se observa focos de condensación. Atelectasia lineal subsegmentaria del lóbulo inferior izquierdo. Múltiples nódulos pulmonares bilaterales, han aparecido nuevas imágenes nodulares y han aumentado de tamaño la mayoría de las lesiones vistas previamente en tomografía del mes de junio. El mayor se ubica en el segmento basal lateral del lóbulo inferior izquierdo y mide 8 mm (medía 6 mm) de diámetro. Pleuras y pericardio normales. Corazón de tamaño normal. Grandes vasos mediastínicos de calibre y trayecto conservado. Algunas placas de ateroma calcificadas en raíz aórtica y coronarias. Catéter venoso central con reservorio subcutáneo en el hemitórax izquierdo y extremo distal en vena cava superior. Linfonodos mediastínicos e hiliares miden menos de 10 mm. en su eje menor. Algunos linfonodos cervicales inferiores y mediastínicos de forma redondeada. Esqueleto torácico sin lesiones infiltrativas ni traumáticas evidentes.
IMPRESIÓN: Nódulo pulmonares bilaterales de mayor tamaño y número en relación a tomografía previa. Resto sin cambios significativos.